HALLAZGOS: Árbol traqueo-bronquial principal permeable. Pulmones adecuadamente insuflados, sin imágenes de condensación ni nódulos. Superficies pleurales y pericardio sin alteraciones. Corazón de tamaño normal. Grandes vasos mediastínicos de trayecto y calibre normales. Reservorio de quimioterapia en región pectoral izquierda, con catéter subclavio izquierdo con su extremo en vena cava superior. Linfonodos mediastínicos de tamaño conservado. Esqueleto torácico sin lesiones.
IMPRESIÓN: Examen sin evidencias macroscópicas de diseminación neoplásica intratorácica.